Hallazgos:
Árbol traqueobronquial principal permeable. Parénquima pulmonar de volumen, y arquitectura conservados, no se demostró nódulos sospechosos ni signos de linfangitis. Superficies pleurales, pericardio sin alteraciones. Corazón y grandes vasos del mediastino de calibre y trayecto conservados, no se demostró adenopatías mediastínicas ni hiliares. En el esqueleto torácico no se demostró lesiones destructivas.

Impresión:
Sin evidencia de diseminación torácica de primario conocido.